TC DE TÓRAX

HALLAZGOS:
Tráquea y bronquios principales permeables. En hemitórax izquierdo se observa moderado derrame pleural loculado, con imágenes lineales densas en su interior (antecedente Pleurodesis). Leve neumotórax tabicado. Disminución de volumen de lóbulo superior y especialmente lóbulo inferior izquierdo. En el pulmón derecho se observan varios pequeños nódulos en el lóbulo superior y lóbulo medio, menores de 1 cm. de aspecto indeterminado. Grandes vasos de calibre y configuración normal. Ateromatosis aórtica. Corazón de tamaño normal. En el mediastino se observan varios linfonodos aumentados de tamaño, destaca uno en situación para-aórtica de 1.8 cm. y uno paraesofágico de 1.2 cm. Adenopatías peri-aórticas y retro-crurales que se observan como aumento difuso de densidad de partes blandas. Adenopatías hiliares izquierdas. Adenopatías axilares bilaterales de hasta 3.8 cm. de diámetro. Moderado enfisema subcutáneo izquierdo. Adenopatía cervical derecha baja de 1.2 cm.

IMPRESIÓN:
Moderado derrame pleural izquierdo y leve neumotórax loculado. Cambios secundarios a Pleurodesis. Adenopatías mediastínicas, hiliar izquierda, axilares y cervical baja derecha, compatible con una enfermedad linfo-proliferativa. Pequeños nódulos pulmonares derechos, de aspecto tomográfico indeterminado que pueden estar en el mismo contexto. Enfisema subcutáneo izquierdo.